HALLAZGOS:
Árbol tráqueo-bronquial principal permeable. Grandes vasos mediastínicos de trayecto y calibre normal. Aumento de grosor generalizado de las paredes bronquiales. Bronquiectasias cilindricas en los segmentos basales del LII, y en menor cuantía en el segmento basal posterior del LID, lobulo medio y língula. Banda atelectásica subsegmentaria asociado a bronquiectasias por tracción en el segmento medial del lóbulo medio y anterior del lobulo superior derecho. Varios nodulos menores de 3 mm de diámetro, que posiblemente representan impactación mucosa de via aérea pequeña. En las zonas comprometidas por las bronquiectasias, se observa parenquima pulmonar hiperlucido y con escasos elementos vasculares, lo que sugiere bronquiolitis constrictiva asociada a las bronquiectasias. No se observa derrame pleural. No se observa linfonodos mediastínicos aumentados de tamaño. Corazón de tamaño normal.

IMPRESIÓN DIAGNÓSTICA:
Bronquiectásias en los lobulos mencionados, asociado a signos sugerentes de bronquiolitis constrictiva. .